Hallazgos: Acentuado signos de enfisema centro lobulillar. Densidades reticulares con bronquiolectasias por tracción en la cortical de ambos lóbulos inferiores sugerentes de fibrosis. Bula de 3,5 cm de diámetro en el segmento basal en lateral del lóbulo inferior izquierdo. Se identifican varios nódulos pulmonares, el mayor de aproximadamente 7 mm en el segmento lateral del lóbulo medio de aproximadamente 7 mm. Arteria pulmonar de calibre normal. No se observa linfonodos mediastínicos aumentados de tamaño. Calcificaciones parietales aórticas. Cámaras cardiacas de tamaño normal.
Impresión diagnóstica: Enfisema pulmonar. Signos de fibrosis cortical en ambos campos pulmonares. Por la ausencia de panal, puede corresponder a una Neumonía intersticial no especifica fibrosa o a un patron atipico de UIP. Numerosos nódulos pulmonares solidos de naturaleza indeterminada.